TC DE TÓRAX

DESCRIPCIÓN DE HALLAZGOS:
Tráquea y bronquios principales permeables. No se observa foco de condensación ni nódulos mayores a 5 mm. Mínimo enfisema pulmonar centrolobulillar. Superficie pleural sin alteraciones. Pericardio fino. Grandes vasos mediastínicos de trayecto y calibre normal. No se observa linfonodos mediastínicos aumentados de tamaño. No se observa lesiones óseas infiltrativas ni traumáticas.

IMPRESIÓN:
Examen sin evidencias de diseminación torácica. Mínimo enfisema pulmonar.